Tomografía computada de tórax

Hallazgos:
Árbol traqueo-bronquial principal permeable. Pulmones adecuadamente insuflados, sin imágenes de condensación ni nódulos sospechosos. Pequeñas opacidades nodulares de morfología poligonal de hasta 5 mm con aspecto de linfonodos intrapulmonares en lóbulo medio (imagen 234) y a izquierda en relación a la cisura mayor (imagen 180). Leve enfisema pulmonar de predominio paraseptal apical bilateral y escasos micronódulos centrolobulillares periféricos. Superficies pleurales y pericardio sin alteraciones. Corazón de tamaño normal. Grandes vasos mediastínicos de trayecto y calibre normales. No se observan linfonodos mediastínicos aumentados de tamaño. Esqueleto torácico sin lesiones infiltrativas evidentes. Fracturas antiguas en arcos costales derechos anteriores séptimo y octavo y en arcos costales posteriores derechos 9ª y 10º, con signos de pseudoartrosis.

Impresión:
Leve enfisema pulmonar. Fracturas costales derechas antiguas.